Descripción de hallazgos:
Tráquea y bronquios permeables con algunas bronquiectasias cilíndricas basales. Pulmones disminuidos de volumen, presentan imágenes de retículo intralobulillar de disposición periférica, bilateral, con predominio en los segmentos posteriores y basales, comprometiendo las superficies diafragmáticas, donde se asocia a vidrio esmerilado y bronquioloectasias por tracción. En fases espirativas no hay evidencias de atrapamiento aéreo categórico. No hay presencia de panalización o micronódulos. Enfisema centrolobulillar leve. Nódulo de 12 mm en el segmento superior del lóbulo inferior, en relación con la cisura mayor (Imagen 145). Nódulos sólidos de hasta 7 mm en el segmento superior del lóbulo inferior izquierdo (imagen 163 y 176). Nódulo sólido subpleural de 8 mm en el segmento basal lateral del lóbulo inferior derecho (imagen 207). Numerosos nódulos calcificados periféricos, bilaterales, menores de 4 mm, en mayor número en las regiones inferiores. Ateromatosis aórtica y de vasos supraaórticos. Placas ateromatosas coronarias. Aumento de calibre del tronco de la arteria pulmonar, mide 37 mm. La relación arteria pulmonar - Aorta es mayor de 1. Corazón de tamaño normal. Linfonodos mediastínicos menores de 10 mm. Tenue nódulo tiroideo derecho 18 mm. Estructuras óseas sin alteraciones traumáticas ni infiltrativas. Espondilosis en segmentos medios dorsales.

Impresión diagnóstica:
Hallazgos compatibles con enfermedad pulmonar difusa con patrón de probable UIP. Signos de osificación pulmonar dendriforme, hallazgo que con mayor de frecuencia se relaciona con UIP. Aumento de calibre de la arteria pulmonar sospechoso de hipertensión pulmonar. Nódulos pulmonares sólidos bilaterales de naturaleza indeterminada. Enfisema pulmonar leve. Ateromatosis aorto - coronaria.